Tomografía computada de tórax
Descripción de hallazgos: Vía aérea principal permeable. No se observan focos de condensación. Nódulos pulmonares de 2 mm en los segmentos lateral del lóbulo medio y anterior del lóbulo superior izquierdo. No se observa derrame pleural ni neumotórax. Grandes vasos mediastínicos de calibre normal. Corazón de tamaño normal. Linfonodos mediastínicos de tamaño normal. Lesiones focales hepáticas hipovasculares, la mayor en el lóbulo izquierdo de 67 mm.
Impresión: Pequeños nódulos pulmonares bilaterales de naturaleza indeterminada. Lesiones focales hepáticas de naturaleza indeterminada, sugerentes de implantes secundarios.